Informe de TC de tórax

Hallazgos:
Examen técnicamente adecuado, con buena opacificación de la arteria pulmonar y sus ramas. No se observan defectos de llene en el árbol arterial pulmonar que sugiera la presencia de trombos. Tronco de la arteria pulmonar de 26 mm de diámetro. Cámaras cardiacas de tamaño conservado, con relación VD/VI < 1. Calcificaciones coronarias. Aorta de calibre conservado, permeable. Ateromatosis cálcica aórtica y de vasos supra aórticos. No se observan linfonodos aumentados de tamaño. Superficies pleurales y pericardio sin alteraciones. Árbol traqueo-bronquial principal permeable. Algunos nódulos centrolobulillares de atenuación en vidrio esmerilado bilaterales. Nódulo calcificado en el segmento basal posterior del lóbulo inferior derecho de 6 mm, de tipo secuelar. Atelectasia subsegmentaria basal derecha asociada a bronquiectasia, de aspecto cicatricial. Esqueleto torácico sin lesiones traumáticas ni infiltrativas evidentes.

Impresión:
Examen sin evidencias de tromboembolismo pulmonar. Nódulos de atenuación en vidrio esmerilado centrolobulillares bilaterales, que pueden estar en el contexto de bronquiolitis. Ateromatosis cálcica aorto-coronaria y de vasos supra aórticos.